Descripción de hallazgos:
Tráquea y bronquios principales permeables. Pulmones adecuadamente insuflados, presenta compromiso difuso caracterizado por aumento de la opacidad en vidrio esmerilado, de distribución preferente en lóbulos inferiores, asociada a bronquiectasias por tracción, que ya estaba presente en estudio previo y no ha variado en forma significativa. No observo nuevas opacidades pulmonares. En la língula se observa un nódulo ovalado, bien delimitado, de aproximadamente 9 mm, sin variación. Nódulo calcificado del lóbulo superior derecho. En el lóbulo superior derecho se observa un nódulo periférico de 5 mm que no ha experimentado variaciones. Aorta y arteria pulmonar de calibre normales. Numerosos ganglios mediastínicos paratraqueales y subcarinales pero menores a 10 mm. No hay derrames pleural ni pericárdico.

Impresión:
Enfermedad pulmonar difusa con elementos de fibrosis de patrón no consistente con UIP, que no ha experimentado variaciones significativas respecto a tomografía computada de septiembre. Nódulos pulmonares de aspecto indeterminado. Adenopatías mediastínicas probablemente en contexto de su enfermedad de base.